TC de tórax
Hallazgos: Árbol traqueo-bronquial principal permeable. No se observa focos de condensación. Nódulos sólidos en el segmento apicoposterior del lóbulo superior derecho (4 mm) y en el segmento basal lateral del lóbulo inferior izquierdo (4 mm), sin cambios significativos respecto estudio previo. No han aparecido nuevos nódulos. Superficies pleurales y del pericardio sin alteraciones. Corazón tamaño normal. Grandes vasos mediastínicos de calibre conservado. Placas aórticas de ateroma calcificadas. Catéter venoso yugular derecho y subclavio izquierdo con extremos distales en vena cava superior. No se observan linfonodos mediastínicos mayores de 10 mm. En el esqueleto torácico no se observan lesiones traumáticas ni destructivas. Cambios degenerativos dorsolumbares. Nódulo tiroideo izquierdo, sin cambios significativos.
Impresión: Control Ca de ovario sin signos de diseminación torácica. Nódulos en el pulmón izquierdo estables. Nódulo tiroideo sin cambios. Ateromatosis aórtica.